Informe de TC de tórax
Hallazgos: Vía aérea principal permeable. Imagen nodular endoluminal de 8 mm. en el aspecto anterior de la tráquea a nivel del arco aórtico. No se observa imágenes de condensación. Atelectasia subsegmentaria basal del lóbulo inferior derecho. Nódulos pulmonares bilaterales, el mayor de 5 mm. en el segmento superior del lóbulo inferior derecho, sin cambios respecto a examen previo. No se observa derrame pleural ni neumotórax. Grandes vasos mediastínico de trayecto y calibre conservados. Corazón de tamaño normal. No se observa linfonodos mediastínicos ni hiliares mayores de 10 mm. Calcificación de 4 mm. en el lóbulo tiroídeo izquierdo. Imagen esclerótico en la cabeza humeral izquierda sin variaciones.
Impresión: Nódulos pulmonares bilaterales sin cambios respecto a examen previo. Area de borde esclerótico de aspecto no agresivo de la cabeza humeral izquierda sin variaciones.